TC de tórax

Hallazgos:
Tráquea y bronquios permeables y de calibre normal. No se observan focos de consolidación pulmonar ni nódulos. Bandas atelectásicas basales bilaterales. Superficies pleurales normales. Grandes vasos de configuración normal. La aorta ascendente mide 36 mm y la aorta descendente 31 mm. El tronco de la arteria pulmonar principal mide 22 mm. Corazón de tamaño normal. Linfonodos mediastínicos de tamaño normal. Linfonodos hiliares bilaterales calcificados. Calcificaciones parietales aórticas y de arterias coronarias. Quiste renal derecho de 17 mm. Cálculo renal derecho de 3 mm. Cálculo renal izquierdo de 5 mm.

Impresión:
Finas bandas atelectásicas basales bilaterales. Ateroesclerosis aórtica y de arterias coronarias. Litiasis renal bilateral. Quiste renal derecho.